Tomografía computada de tórax

Hallazgos:
Tráquea de morfología en vaina de sable, como se observa en caso de enfermedad pulmonar obstructiva. Enfisema pulmonar moderado a severo, centro lobulillar y paraseptal mayor en los lóbulos superiores, particularmente el lóbulo superior derecho. Disminución de volumen en el lóbulo superior izquierdo y banda parenquimatosa de aspecto cicatricial. También se observan bandas parenquimatosas y disminución de volumen en el segmento anterior del lóbulo superior derecho. No se observan focos de condensación ni nódulos sospechosos. No se observa derrame pleural. Engrosamiento pleural en la región anterior del hemitórax derecho de hasta 6 mm de diámetro, de contorno irregular, con una calcificación en su espesor y que se relaciona con la disminución de volumen del segmento anterior; posiblemente secuelar. Grandes vasos mediastínicos de trayecto y calibre conservado. Calcificaciones parietales aórtica. Corazón de tamaño normal. Leve cantidad de líquido pericárdico. Linfonodos hiliares y mediastinicos de tamaño normal. No se observan adenopatías supraclaviculares o axilares. No se observan lesiones óseas destructivas. Quistes hepáticos. Colelitiasis.

Impresión:
Enfisema pulmonar moderado - severo. Leves cambios cicatricales en el lóbulo superior izquierdo y segmento anterior del lóbulo superior derecho. Engrosamiento pleural derecho de aspecto secuelar. Arterioesclerosis aórtica. Colelitiasis.